Tomografía computada de tórax

Hallazgos:
Con el estudio se confirma una trombosis que ocupa completamente el lumen de la vena yugular interna derecha insinuándose hacia la confluencia yúgulo subclavia. La vena subclavia derecha, yugular y subclavia izquierda así como los troncos venosos y la vena cava superior se ven permeables. El tronco de la arteria pulmonar y sus ramas principales se ven permeables y de calibre normal, sin embargo hay un pequeño trombo en rama segmentaria antero-medial del lóbulo inferior izquierdo. Corazón de tamaño normal. Aorta torácica de calibre conservado, sin alteraciones parietales. Los pulmones poco insuflados, con abundantes bandas atelectásicas en lóbulos inferiores, no hay áreas de condensación ni signos de infarto pulmonar. No se observa derrame pleural ni pericárdico. Las imágenes del abdomen superior muestran escaso neumoperitoneo, y cambios postquirúrgicos de la línea media supraumbilical con edema omental.

Impresión:
Trombosis yugular interna derecha. Tromboembolismo pulmonar en una pequeña rama subsegmentaria del lóbulo superior izquierdo. No hay signos de sobrecarga del ventrículo derecho ni hipertensión pulmonar. Atelectasias bibasales.